TC de tórax

Descripción de hallazgos:
Árbol tráqueo-bronquial principal permeable. Grandes vasos mediastínicos de trayecto y calibre normal. Tronco de arteria pulmonar normal, mide 25 mm. Moderado enfisema, asociado a nódulos agrupados de distribución peri linfática de predominio en ambos lóbulos superiores. En ambos lóbulos superiores, de predominio a izquierda se observa confluencia de los nódulos, conformando opacidades focales de contornos irregulares, el mayor de 2,5 cm, con algunas calcificaciones en su espesor. Escaso patrón reticular hacia las bases, con algunas áreas de fibrosis. No se observa derrame pleural. Adenopatías mediastínicas, paraaorticas, aortopulmonares, paratraqueales, subcarinales, hasta 15 mm algunos calcificados. Corazón de tamaño normal. Pericardio normal. Calcificaciones parietales aorticas.

Impresión diagnóstica:
Los hallazgos descritos son compatibles con una neumoconiosis (Silicosis), con focos de fibrosis masiva progresiva. Moderado enfisema. Ateromatosis calcica de aorta.